TOMOGRAFÍA COMPUTADA DE TÓRAX

HALLAZGOS:
Árbol traqueo-bronquial principal permeable. Artefacto de movimiento respiratorio en bases. Opacidades en vidrio esmerilado en segmento posterior del lóbulo superior derecho y en segmentos basales del lóbulo inferior derecho. Atelectasias subsegmentarias bibasales de predominio derecho. Nódulos de 4 y 7 mm en segmento basal anterior del lóbulo inferior derecho. Opacidades nodulares alargadas de hasta 19 mm en los segmentos basales posterior y lateral del lóbulo inferior derecho, que pueden estar dentro el lumen bronquial. Superficies pleurales y pericardio sin alteraciones. Corazón de tamaño aumentado. Grandes vasos mediastínicos de trayecto conservado. La arteria pulmonar mide 25 mm y la aorta ascendente 41 mm. No se observa linfonodos mediastínicos aumentados de tamaño. Lesión esclerótica cortical de aspecto no agresivo en arco anterior de tercera costilla izquierda. No se observan lesiones óseas traumáticas ni destructivas. Leve disminución de altura anterior de cuerpos vertebrales dorsales medios. Aumento de volumen de la cabeza esternal del músculo esternocleidomastoideo izquierdo, inespecífico. Nódulo con densidad tejido adiposo entre los músculos de la región paravertebral dorsal superior izquierda de 39 mm.

IMPRESIÓN DIAGNÓSTICA:
Opacidades en vidrio esmerilado en lóbulos superior e inferior derechos, de aspecto inflamatorio. Nódulos pulmonares en lóbulo inferior derecho, de naturaleza indeterminada, se sugiere control. Corazón aumentado de tamaño y dilatación de aorta ascendente. Nódulo de estirpe lipomatosa intermuscular paravertebral dorsal izquierdo, posiblemente lipoma.